TC DE TÓRAX

HALLAZGOS:
Árbol tráqueo-bronquial principal permeable. Grandes vasos mediastínicos de trayecto y calibre normal. Las opacidades pulmonares multifocales visibles en examen previo han disminuido en forma significativa. Persisten algunas áreas de atenuación en vidrio esmerilado de distribución al azar y escasas imágenes de bronquiolectasias por tracción que indican fenómenos de fibrosis. No se observan áreas de panalización. No se observa derrame pleural. No se observa linfonodos mediastínicos aumentados de tamaño. Corazón de tamaño normal. Tiroides de tamaño aumentado.

IMPRESIÓN DIAGNÓSTICA:
Enfermedad pulmonar difusa con disminución significativa respecto a estudio previo. Bocio difuso. Se sugiere estudio con contraste para evaluación de trombo en arco aórtico descrito en estudio previo.